Tomografía computada de tórax
Hallazgos: Árbol tráqueo-bronquial principal permeable. Grandes vasos mediastínicos de trayecto normal. Aumento de calibre de la aorta ascendente hasta 41 mm. Placas calcificadas en las paredes aórticas. Pequeños nódulos calcificados de aspecto benigno en el segmento lingular inferior y segmento posterior del LSD. No se observa derrame pleural. No se observa linfonodos mediastínicos aumentados de tamaño. Linfonodos paraaórticos calcificados. Corazón de tamaño normal.
Impresión: Examen sin evidencias de diseminación intratorácica de su enfermedad de base. Dilatación de aorta ascendente.